DESCRIPCIÓN DE HALLAZGOS:
Examen técnicamente adecuado, con buena opacificación de la arteria pulmonar y sus ramas. No se observa defectos de llene en el árbol arterial pulmonar compatibles con trombos. Tronco de la arteria pulmonar de calibre normal, mide 24 mm de diámetro. Cámaras cardiacas de tamaño conservado, con relación VD/VI < 1. No se observa derrame pericárdico. Ateromatosis calcificada aórtica. No se observa linfonodos mediastínicos aumentados de tamaño. Árbol traqueo-bronquial principal permeable. Secreciones en el lumen de la tráquea. Atelectasia parcial de los lóbulos inferiores. No se observa nódulos sospechosos. Mínimo enfisema pulmonar centrolobulillar. Moderado derrame pleural bilateral. Esqueleto torácico sin lesiones infiltrativas evidentes. Leve disminución de altura anterior del cuerpo vertebral T5. Tiroides aumentada de tamaño en forma difusa, con calcificaciones puntiformes en su interior, determina disminución de calibre de la tráquea.

IMPRESIÓN DIAGNÓSTICA:
Examen sin evidencias de tromboembolismo pulmonar. Atelectasias parciales bibasales. Moderado derrame pleural bilateral. Ateromatosis calcificada aórtica. Bocio difuso. Leve acuñamiento de T5.